TC de tórax
Hallazgos: Tráquea y bronquios fuentes permeables. Tenues opacidades en vidrio esmerilado en lóbulos superiores, de predominio apical. No se observan focos de condensación. Derrame pleural bilateral de moderada¿ cuantía, con atelectasia pasiva de los lóbulos inferiores. Superficie pleural evaluable, sin alteraciones. Leve derrame pericárdico. Leve dilatación de la aorta ascendente, que mide hasta 44 mm. Placas calcificadas en aorta, coronarias y en los planos de las vávulas aórtica y mitral. El tronco de la arteria pulmonar mide 25 mm. Arteria subclavia derecha y origen de la arteria vertebral izquierda del cayado aórtico como variantes anatómicas (subclavia aberrante). Corazón aumentado de tamaño. No observo linfonodos mediastínicos mayores de 10 mm. Esqueleto torácico sin lesiones traumáticas ni infiltrativas evidentes. Catéter venoso subclavio derecho con extremo distal en vena cava superior.
Impresión: Opacidades en vidrio esmerilado de predominio apical bilateral inespecíficas. Moderado derrame pleural bilateral con atelectasia pasiva de los lóbulos inferiores. Dilatación de la aorta ascendente. Ateromatosis aorto coronaria.